TC de tórax

Hallazgos:
Árbol tráqueo-bronquial principal permeable. Presencia de pequeño traqueocele. Grandes vasos mediastínicos de trayecto y calibre normal. Pulmones bien insuflados, sin imágenes de condensación ni nódulos sospechosos. No se observa derrame pleural. No se observan linfonodos mediastínicos aumentados de tamaño. Corazón de tamaño normal. Nódulo tiroideo izquierdo de 17 mm. Pequeña hernia de Bochdalek izquierda con contenido adiposo.

Impresión:
Nódulo tiroideo izquierdo.